HALLAZGOS: Árbol traqueo-bronquial principal permeable. No se observa focos de condensación ni nódulos mayores de 5 mm. Atelectasias de los segmentos basales posteriores de los lóbulos inferiores. Leve engrosamiento septal bibasal, mayor a derecha. Leve derrame pleural bilateral. Superficie pericárdica sin alteraciones. Corazón de tamaño normal. Grandes vasos de calibre y trayecto normales. No se observa linfonodos mediastínicos mayores de 10 mm. Foco de enostosis cuerpo vertebral de T9 y cabeza humeral derecha, esqueleto torácico sin lesiones traumáticas ni infiltrativas. Catéter venoso subclavio derecho, con extremo distal en vena cava superior.
IMPRESIÓN: Derrame pleural bilateral leve.